INFORME DE TC DE TÓRAX
HALLAZGOS: Árbol tráqueo-bronquial principal permeable. Grandes vasos mediastínicos de trayecto y calibre normal. Numerosos nódulos pulmonares y subpleurales bilaterales, el mayor de ellos en el lóbulo superior izquierdo en región peribroncovascular que mide 18 mm aproximadamente, sin cambios significativos respecto a examen previo del día 03/05/13. Adenopatía mediastínicas e hiliares. Las hiliares determinan leve compresión del bronquio del segmento superior del lóbulo derecho y apicoposterior izquierdo. No se observa derrame pleural. Corazón de tamaño normal. Cambios degenerativos de columna dorso-lumbar.
IMPRESIÓN: Múltiples nódulos pulmonares sin cambios significativos respecto a examen previo. Adenopatías mediastínicas e hiliares sin cambios.